Informe de TC de tórax
Hallazgos: Examen técnicamente adecuado, con buena opacificación del el tronco de la arteria pulmonar y sus ramas principales. No se visualizan defectos de llene endoluminales compatible con trombos. Tronco de la arteria pulmonar dilatada, mide de 32 mm. Leve elongación de arterias pulmonares principales. No se observa de derrame pleural ni pericárdico. Corazón aumentado de tamaño, con relación VD / VI conservada. Foco de condensación y opacidad en vidrio esmerilado en segmento apical del lóbulo superior derecho. También existen otros pequeños focos de condensación nodulares peribroncovasculares y vidrio esmerilado en lóbulo superior derecho, lóbulo medio y uno de mayor tamaño en el segmento apicoposterior de lóbulo superior izquierdo. Atelectasia subsegmentaria lingular. Aorta de calibre y trayecto normales, con placas calcificadas parietales. Calcificación en el plano valvular aórtico y en anillo mitral. Calcificación en arterias coronarias. Vasos supraaórticos con placas ateromatosas calcificadas. Elongación de arterias carótidas comunes. No se identifican adenopatías mediastínicas ni axilares. Pequeña hernia hiatal por deslizamiento. Esqueleto torácico sin lesiones aspecto destructivo infiltrativo evidentes. Signos de osteodistrofia en cuerpos vertebrales. En segmentos visualizados del abdomen se observan clips quirúrgicos en fondo gástrico y daño hepático crónico con signos de hipertensión portal caracterizada por ascitis y esplenomegalia.
Impresión diagnóstica: Examen sin evidencia tromboembolismo pulmonar. Focos de condensación con uno predominante en lóbulo superior derecho y opacidades nodulares bilaterales con áreas de vidrio esmerilado, de aspecto inflamatorio infeccioso. Dilatación del tronco de la arteria pulmonar, que puede reflejar hipertensión pulmonar. Ateromatosis aortocoronaria y de vasos supraaórticos. Daño hepático crónico con signos de hipertensión portal.